Tomografía computada de tórax

Descripción de hallazgos:
Árbol tráqueo-bronquial principal permeable. En la língula inferior se identifica un foco de relleno alveolar con algunas burbujas aéreas en su interior. Se aprecia otra área de similares característica en el lóbulo inferior izquierdo. Adyacentes a estos hallazgos se aprecia una fractura no desplazada del arco anterior de la sexta costilla izquierda y otra fractura conminuta, desplazada y con sus segmentos óseos cabalgados, en el arco posterior de la costilla 11 del mismo lado. No se observan nódulos pulmonares mayores a 4 mm. Tampoco hay neumotórax ni derrame pleural. No se observa linfonodos mediastínicos aumentados de tamaño. Corazón de tamaño normal.

Impresión diagnóstica:
Focos de relleno alveolar en la língula y en el LII, que dado el contexto clínico son compatibles con áreas de contusión pulmonar como primera posibilidad. Fracturas costales de las costillas 6 y 11 a izquierda.